TC de tórax

Hallazgos:
Extenso derrame pleural izquierdo, asociado a neumotórax de gran cuantía. Hernia diafragmática izquierda, con paso de epiplón y colon hacia la cavidad torácica. Drenaje pleural basal izquierdo. Su extremo distal se observa rodeado por tejido adiposo epiplóico, ubicándose adyacente al colon ascendido. Pulmón derecho sin alteraciones. Acúmulo de secreciones en tráquea y bronquio fuente izquierdo. Colapso global y condensación del pulmón izquierdo. Cámaras cardíacas de tamaño normal. Mediastino discretamente desviado hacia la derecha. Enfisema subcutáneo en la pared torácica izquierda.

Impresión:
Hidroneumotórax izquierdo a tensión. Hernia diafragmática izquierda.